Informe de TC de tórax

Hallazgos:
Traquea y bronquios principales permeables. Pulmones bien insuflados, no se observan imágenes de condensación ni nódulos pulmonares. Como variante anatómica se observa cisura ácigos. Pequeña atelectasia lineal basal izquierda. No se identifica neumotórax ni derrame pleural. Corazón de tamaño normal. No se observa derrame pericárdico. Aorta torácica permeable y de calibre conservado. No se observan cambios significativos respecto al examen previo de la gran masa sólida infiltrativa y mal delimitada que compromete la región cervical inferior, supero clavicular y la pared torácica anterolateral derecha, que engloba estructuras vasculares Su diámetro anteroposterior a nivel de la tercera cosilla es de 14 cm . Arteria subclavia y axilar permeables de trayecto y calibre conservado. Las masas supraclaviculares izquierda y axilar se observan de similar tamaño que en estudio previo, es así como la adenopatia yugular baja izquierda, tomada como ejemplo en estudio previo, mide actualmente 36 mm (antes 36 mm) Venas cava superior e inferior permeables, de calibre conservado. Persiste edema de la pared del hemitórax derecho. Esqueleto torácico sin alteraciones.

Impresión diagnóstica:
Control de LNH difuso con gran masa axilar a derecha y cervicales y supraclaviculares bilaterales, de similar tamaño que en estudio previo. Persisten sin cambios, los signos de compresión de las venas yugular y subclavia derechas. Edema parietal de hemitórax derecho, sin cambios. No se identifica derrame pleural.